TC DE TÓRAX
ANTECEDENTES: Neumonía por influenza, Síndrome de distress respiratorio.
HALLAZGOS: Vía aérea principal permeable, con tubo endotraqueal con extremo distal a 20 mm de la carina. Condensaciones extensa de ambos lóbulos inferiores en su totalidad. Otros pequeños focos de condensación en el segmento anterior del lóbulo superior derecho. Derrame pleural bilateral leve. Corazón impresiona de tamaño aumentado. Pericardio fino. Grandes vasos mediastínicos de trayecto y calibre normal. El tronco de la arteria pulmonar es de 29 mm. Catéter venoso central subclavio derecho con extremo distal en vena cava superior y catéter venoso central subclavio izquierdo con extremo distal en vena braquiocefálica izquierda. No se observan linfonodos mediastínicos aumentados de tamaño. Numerosas lesiones osteolíticas en relacion a su enfermedad de base Tornillos de fijación en cuerpo de T12.
IMPRESIÓN: Neumonía multifocal con condensaciones extensas en ambos lóbulos inferiores y en lóbulo superior derecho. Derrame pleural bilateral leve.